INFORME DE TC DE TÓRAX
DESCRIPCIÓN DE HALLAZGOS: Vía aérea central permeable. No se observan focos de condensación ni nódulos sospechosos. Fina banda atelectásica en lóbulo medio. Superficies pleurales sin alteraciones. No se observa derrame pericárdico. Grandes vasos mediastínicos de trayecto y calibre habituales. Corazón de tamaño normal. Escasas calcificaciones en vasos coronarios izquierdos. No se identifican linfonodos mediastínicos, hiliares ni axilares mayores de 10 mm. Reservorio de quimioterapia en región pectoral derecha con extremo distal del catéter en vena cava superior. Esqueleto torácico sin lesiones óseas traumáticas ni infiltrativas evidentes.
IMPRESIÓN: Estudio sin evidencia diseminación intratorácica de primario conocido. Ateromatosis coronaria.